Tomografía computada de tórax
Hallazgos: Árbol tráqueo-bronquial principal permeable. Grandes vasos mediastínicos de trayecto y calibre normal. No se observa signos de enfermedad pulmonar intersticial. Nódulo pulmonar solido de 7 mm en el lóbulo inferior izquierdo ( imagen 225). Pequeño nodulo subsolido de 4 mm en el segmento apical del lóbulo superior derecho (imagen 55). No se observa derrame pleural. No se observa linfonodos mediastínicos aumentados de tamaño. Corazón de tamaño normal. Calcificacion de la glándula SSRR derecha.
Impresión diagnóstica: Pequeños nodulos pulmonares de naturaleza indeterminada. Sin evidencias de enfermedad pulmonar intersticial.